TOMOGRAFÍA COMPUTADA DE TÓRAX

HALLAZGOS:
Árbol traqueo-bronquial principal permeable. No se observa imágenes de condensación. Banda atelectásica cicatricial en segmento superior del LID. Tenue retículo en el aspecto basal posterior de ambos campos pulmonares, mayor a derecha, sin cambios. Quiste aéreo de pared fina de 9 mm en el segmento anterior del lóbulo superior derecho, inespecífico. Nódulos pulmonares sólidos de hasta 4 mm en el lóbulo superior derecho (imágenes 121, 139, 158) y subpleural de hasta 5 mm en el segmento lateral del LII (imágenes de 169 y 251), los cuales no han variado de tamaño. No han aparecido nuevos nódulos. No se observa derrame pleural. Pericardio sin alteraciones. Corazón con leve dilatación de cámaras derechas. Calcificaciones en arterias coronarias. Grandes vasos mediastínicos de trayecto y calibre conservados. Placas de ateroma parcialmente calcificadas del arco aórtico, troncos supraaórticos y aorta descendente. No se observan adenopatías. Linfonodo calcificado subcarinal. Nódulo tiroideo a izquierda con calcificaciones gruesas, sin cambios significativos. Pequeña hernia hiatal por deslizamiento. No se han agregado lesiones óseas de aspecto agresivo. Hemangiomas en cuerpos vertebrales dorsales sin cambios.

IMPRESIÓN:
Estabilidad de los nódulos pulmonares bilaterales. Leve dilatación de cámaras cardíacas derechas. Resto del estudio sin cambios significativos que consignar.